TC de tórax

Hallazgos:
Tráquea y bronquios principales permeables. Estructuras vasculares mediastínicas de trayecto y calibre normales. Escasas placas calcificadas en las paredes aórticas. Cámaras cardíaca de tamaño normal. Pericardio fino. No se observa linfonodos mediastínicos aumentado de tamaño. No se observa foco de condensación ni nódulos pulmonares sospechosos mayores 5 mm de diámetro. Superficie pleural lisa.

Impresión:
Ateromatosis aórtica leve.